INFORME DE TC DE TÓRAX

ANTECEDENTES CLÍNICOS:
Progresión de enfermedad, sospecha de neumonitis por hipersensibilidad. No se cuenta con exámenes previos.

HALLAZGOS:
Vía aérea principal permeable, con dilatación difusa de la tráquea y bronquios principales. Pulmones disminuidos de volumen. Compromiso pulmonar difuso caracterizado por fibrosis peribroncovascular bilateral asociada a leve engrosamiento septal periférico y algunas áreas de atenuación en mosaico. No se observa panalización. Tampoco se identifica focos de condensación ni nódulos de morfología sospechosa. No se observa derrame pleural. Grandes vasos mediastínicos permeables. El tronco de la arteria pulmonar mide 29 mm. Corazón de tamaño conservado. No se observa derrame pericárdico. Calcificaciones en arterias coronarias. Algunos linfonodos subcarinales e hiliares derechos levemente aumentados de tamaño hasta 11 mm. Calcificación mamaria izquierda. No se observa lesiones óseas destructivas. Incurvación escoliótica de columna dorsal superior de convexidad izquierda.

IMPRESIÓN:
Enfermedad pulmonar difusa fibrosante que, por sus características, puede corresponder a una neumonitis por hipersensibilidad en etapa crónica. Ateromatosis coronaria. Pequeñas adenopatías mediastínicas e hiliares derechas.